Tomografía computada de tórax
Hallazgos: Árbol tráqueo-bronquial principal permeable. Grandes vasos mediastínicos de trayecto y calibre normal. Escasas calcificaciones parietales en arteria subclavia izquierda. Pulmones bien insuflados. Opacidad en banda en segmento inferior de la língula, marginada por opacidades en arbol en brote. No se observan nódulos. No se observa derrame pleural. No se observa linfonodos mediastínicos aumentados de tamaño. Corazón de tamaño normal.
Impresión: Sugerente de un foco periférico de condensacion en la lingula.